Hallazgos:
Arbol traqueobronquial principal permeable. Nódulo de 4 mm en segmento basal lateral izquierdo. No se observan imágenes de condensación. No se observa derrame pleural ni neumotórax. Vasos mediastínicos de calibre y trayecto habitual. En relacion a la pared posterior de la vena cava superior se observa saliente del perfil, de forma sacular de 3 cm de longitud , compatible con pseudoaneurisma. El extremo distal del cateter ingresa a esta formación sacular. Algunas placas de ateroma calcificadas en arco aórtico. Linfonodos mediastínicos de tamaño normal. Corazón de tamaño normal. No se observa derrame pericárdico. Varios nódulos hipodensos en glándula tiroides. Catéter venoso en vena yugular interna derecha, asociado a trombosis de ésta, con extremo distal en vena cava superior.

Impresión diagnóstica:
Nódulo pulmonar basal izquierdo inespecífico. Nódulos tiroideos. Ateromatosis cálcica aórtica. Pseudonaneurisma de vena cava superior